Hallazgos: Aorta torácica con placas mixtas, predominantemente en el arco aórtico. Ateromatosis calcificada en región sinusal. No se identifica hematomas, área de estenosis ni flaps de disección. Las medidas de la raíz aórtica son: Anillo valvular: 24 mm. Región sinusal: 29 x 31 x 28 mm. Unión sino tubular: 24 mm. Aorta ascendente: 31 mm. Cayado 30 mm Descendente: 29 mm Válvula aórtica tricúspide. Tronco de la arteria pulmonar de 27 mm. Restantes grandes vasos mediastínicos de calibre trayecto conservado. Catéter yugular derecho con extremo distal en vena cava superior. Corazón de tamaño normal. Ateromatosis calcificada de vasos coronarios. No se identifica derrame pericárdico. No se observa derrame pleural. No se identifican adenopatías. Vía aérea central permeable. Escaso contenido mucoso en tráquea. Estabilidad de tamaño de los nódulos sólido en el segmento basal posterior del lóbulo inferior derecho (imagen 243, serie 1) y en el segmento superior del lóbulo inferior izquierdo, de 15 y 11 mm respectivamente. No han aparecido focos de condensación ni otros nódulos sospechosos. Leve enfisema paraseptal, predominantemente en ambos lóbulos superiores. Esqueleto sin lesiones infiltrativas.
Impresión: Estabilidad de tamaño de los nódulos pulmonares bilaterales. Leve enfisema pulmonar.